TC de tórax

Hallazgos:
Arbol tráqueo bronquial principal permeable. No observo nódulos pulmonares. Mínimo derrame pleural derecho. En el mediastino no hay adenopatías. Aorta y la arteria pulmonar de calibre normal. Corazón de tamaño normal. Reservorio y quimioterapia en pared torácica superior izquierda, extremo distal de catéter a nivel de vena cava superior. Pequeño nódulo tiroídeo derecho de unos 5 mm.

Impresión diagnóstica:
Mínimo derrame pleural derecho. Diminuto nódulo tiroídeo derecho.